Tomografía computada de tórax

Descripción de hallazgos:
Árbol traqueo-bronquial principal permeable. Moderado enfisema centrolobulillar difuso de predominio en lóbulos superiores. Pulmones sin imágenes de condensación. Áreas de retículo en la periferia pulmonar, de predominio en los lóbulos inferiores, asociado a escasas bronquiolectasias por tracción. No se observa panal. Nódulo poligonal de 3 mm en la cisura menor (imagen 163), , el aspecto de linfonodo intrapulmonar . Superficies pleurales y pericardio sin alteraciones. Corazón de tamaño normal. Ateromatosis aortica con placas hipodensas ulceradas en la aorta descendente. Calcificaciones en arterias coronarias. Grandes vasos mediastínicos de trayecto y calibre normales. No se observa linfonodos mediastínicos aumentados de tamaño. Esqueleto torácico sin lesiones traumáticas ni infiltrativas evidentes.

Impresión diagnóstica:
Examen sin hallazgos de diseminación torácica de su enfermedad de base. Moderado enfisema asociado a fibrosis pulmonar. Ateromatosis aortica y coronaria.